Hallazgos: Examen técnicamente adecuado, con buena opacificación de la arteria pulmonar y sus ramas. No se observan defectos de llene en el árbol arterial pulmonar que sugieran trombos. Tronco de la arteria pulmonar normal, mide 25 mm de diámetro. Cámaras cardiacas de tamaño conservado, con relación VD/VI < 1. Leve cantidad de líquido pericárdico. Grandes vasos mediastínicos sin alteraciones. Como variante anatómica la arteria vertebral izquierda se origina del arco aórtico. No se observan linfonodos mediastínicos aumentados de tamaño. Leve derrame pleural bilateral. Árbol traqueo-bronquial principal permeable. No se observan imágenes de condensación ni nódulos sospechosos. Atelectasias bibasales asociadas al derrame. Esqueleto torácico sin lesiones traumáticas ni infiltrativas evidentes. Bocio.
Impresión diagnóstica: Examen sin evidencias de tromboembolismo pulmonar. Leve derrame pleural bilateral. Atelectasias pasivas bibasales.